TOMOGRAFÍA COMPUTADA DE TÓRAX

DESCRIPCIÓN DE HALLAZGOS:
Árbol traqueobronquial principal permeable. Leve engrosamiento difuso de las paredes bronquiales. Bandas atelectásica bibasales. Parénquima pulmonar sin imágenes de condensación. Algunos nódulos pulmonares menores de 4 mm, de aspecto benigno. Superficies pleurales y pericardio sin alteraciones. Hernia hiatal por deslizamiento. Corazón de tamaño normal. Grandes vasos mediastínicos de trayecto y calibre normales. Algunas placas calcificadas en aorta. No se observan linfonodos mediastínicos aumentados de tamaño. No se aprecian lesiones óseas traumáticas ni destructivas.

IMPRESIÓN:
Engrosamiento de las paredes bronquiales, inespecífico. Hernia hiatal por deslizamiento. Ateromatosis de la aorta.